INFORME DE TC DE TÓRAX
HALLAZGOS: Insuflación pulmonar adecuada. Aumento de la densidad del parénquima pulmonar en vidrio esmerilado, con algunos lobulillos respetados. Corazón y vasos del mediastino de calibre y trayecto normal. Moderado derrame pericárdico, con realce lineal del pericardio. Derrame pleural bilateral de escasa cuantía. Numerosos ganglios mediastínicos pero de calibre menor a los 10 mm. No observo focos de consolidación pulmonares. No observo lesiones óseas destructivas. Tiroides aumentada de tamaño de aspecto nodular.
IMPRESIÓN: Aumento de la densidad del parénquima pulmonar en vidrio esmerilado que en el contexto del paciente puede representar edema intersticial vs reacción a drogas entre otras posibilidades. Cardiomegalia. Derrame pericárdico. Leve derrame pleural bilateral. Bocio nodular.